TC de tórax

Hallazgos:
Árbol tráqueo-bronquial principal permeable. Grandes vasos mediastínicos de trayecto y calibre normal. Lobectomia media. Se observan varios nódulos pulmonares en ambos campos pulmonares, los de mayor tamaño están ubicados en los lóbulos inferiores, miden 6 mm y 3 mm en el segmento basal lateral derecha e izquierda, respectivamente. El nódulo de 2 mm ubicado en el lóbulo superior izquierdo, descrito en tomografia computada previa, no se observa. No se observa derrame pleural. No se observa linfonodos mediastínicos aumentados de tamaño. Corazón de tamaño normal.

Impresión:
Control de nódulos pulmonares, sin cambios significativos respecto a exámenes previos. El nódulo nuevo visualizado en examen anterior ya no se observa.